TC DE TÓRAX
DESCRIPCIÓN DE HALLAZGOS: Vía aérea principal permeable, con algunas secreciones en la tráquea y bronquios fuentes. No se observa focos de condensación pulmonar. No se observa derrame pleural. Pequeños nódulos pulmonares calcificados bilaterales, benignos. No se observa nódulos sospechosos. Tenues densidades micronodulares en los lóbulos superiores, posiblemente por bronquiolitis respiratoria relacionada al hábito tabáquico. Áreas de enfisema centrolobulillar y paraseptal bilateral. Grandes vasos del mediastino permeables y de calibre conservado. Corazón de tamaño normal. Calcificaciones los velos de la válvula aórtica. No se observa adenopatías mediastínicas ni hiliares. Esqueleto torácico sin lesiones destructivas.
IMPRESIÓN: Enfisema pulmonar leve.